TC de tórax

Hallazgos:
Tráquea y bronquios principales permeables. No se identifican imágenes de condensación ni nódulos sospechosos. Pequeños nódulos calcificados bilaterales menores de 3 mm (imagen 246, 196, 189) benignos. Pericardio y superficie pleural sin alteraciones. Grandes vasos mediastínicos de calibre y trayecto conservados. Corazón de tamaño normal. No se identifica linfonodos mediastínicos aumentados de tamaño. No se observan signos de neumomediastino ni colecciones mediastínicas. Esqueleto torácico sin lesión de aspecto infiltrativo ni destructivas evidentes.

Impresión:
Examen sin hallazgos patológicos significativos.